Informe de TC de tórax

Descripción de hallazgos:
Examen técnicamente adecuado, con adecuada opacificación de la arteria pulmonar y sus ramas. Resolución casi completa del tromboembollismo pulmonar bilateral, persistiendo sólo compromiso en el segmento basal posterior del lóbulo inferior derecho. Tronco de la arteria pulmonar de 19 mm de diámetro. Corazón de tamaño normal, con relación VD/VI < 1. Leve derrame pericárdico, de similar cuantía. Aorta permeable. Ateromatosis aórtica, con pequeña placa ulcerada, y dilatación hasta 32 mm en el arco aórtico, sin variaciones. Ateromatosis coronaria y de vasos supraaórticos. Vía aérea principal permeable. Pequeños focos de condensación triangulares bilaterales, sugerentes de infarto pulmonar, sin cambios. Nódulos y micronódulos pulmonares bilaterales difusos, de distribución aleatoria, sin variaciones. No se observa derrame pleural. Adenopatías hiliares derechas de hasta 10 mm, sin cambios. No se observan lesiones óseas de aspecto agresivo.

Impresión:
Disminución significativa del tromboembolismo pulmonar bilateral, con persistencia de compromiso segmentario en el lóbulo inferior derecho. Estabilidad del leve derrame pericárdico y resolución del derrame pleural laminar bilateral. Resto del estudio sin cambios significativos.